TC DE TÓRAX
HALLAZGOS: Prótesis de aorta ascendente, sin signos de complicación. Prótesis endovascular situada en lumen verdadero de la aorta descendente torácica, que se extiende desde T9 a T11. Trombosis del lumen falso en relación a la porción proximal de la endoprótesis. Placas calcificadas parietales marginales en la aorta descendente sin variaciones. Orígenes de los troncos supraaórticos permeables. Medidas de la aorta: Segmento Medida (mm) Anillo valvular 30 x 24 Porción sinusal 40 x 39 x 38 Unión sinotubular 39 x 29 Aorta ascendente 35 x 33 Arco aórtico transverso 36 x 36 Arco aórtico distal 38 x 34 Istmo 32 x 33 A nivel de la endoprótesis el lumen aórtico mide 34 x 32 mm y la aorta mide 59 x 64 mm. Tronco de la arteria pulmonar de 28 mm de diámetro. Corazón levemente aumentado de tamaño, con relación VD/VI < 1. Placas de ateroma calcificadas en arterias coronarias. Linfonodos mediastínicos de tamaño normal. Superficies pleurales y pericardio sin alteraciones. Árbol traqueo-bronquial principal permeable. Pulmones sin focos de condensación. Pequeño nódulo pulmonar en LID de 2 mm (imagen 96) sin cambios. No se observa nódulos sospechosos. Suturas metálicas de estereotomía, sin fracturas. Electrodo de estimulación epipericárdico, en espacio prevascular. Suturas metálicas axilares derecha.
IMPRESIÓN DIAGNÓSTICA: Prótesis de aorta ascendente y endoprótesis de aorta descendente, sin signos de complicación y sin cambios respecto a estudio previo.